TC de tórax

Antecedentes clínicos:
Obs TEP. Siete días postoperatorio hernia femoral derecha + resección intestinal.

Hallazgos:
Artefacto por movimiento respiratorio y adquisición en espiración. Adecuado contraste de la arteria pulmonar y sus ramas principales. No se observa defectos de llene sugerentes de trombos. Tronco arterial pulmonar de calibre normal. Aorta torácica permeable y de calibre conservado, con placas de ateroma calcificadas parietales. Corazón levemente aumentado de tamaño. No se observa derrame pericárdico. Calcificaciones coronarias. No se observa adenopatías mediastínicas. No se identifica derrame pleural. Vía aérea principal permeable. No se observa focos de condensación. Atelectasias bibasales. Nódulos calcificados pulmonares bilaterales, benignos Esqueleto torácico sin lesiones infiltrativas. Nódulos tiroideos hipodensos bilaterales, mayor a derecha de 10 mm.

Impresión:
Sin evidencias de tromboembolismo pulmonar. Ateromatosis aortocoronaria.